Tomografía computada de tórax

Hallazgos:
Artefacto por movimiento respiratorio, especialmente en las bases pulmonares. Árbol traqueo-bronquial principal permeable. Engrosamiento de paredes bronquiales e impactación mucosa en el segmento anterior del lóbulo superior izquierdo y en lóbulos inferiores. Imagen nodular de 11 mm en el segmento anterior del lóbulo superior derecho (imagen 153). Nódulos adosados a pleura de 4 mm (imagen 190) y de 5 mm (imagen 214) en el segmento lateral del lóbulo medio, de 5 mm en el segmento basal lateral del lóbulo inferior izquierdo (imagen 195) y de 4 mm en el segmento ápico - posterior del lóbulo superior izquierdo (imagen 66). Atelectasia parcial del segmento medial del lóbulo medio asociado a bronquiectasias, de aspecto cicatricial. Retículo intralobulillar y algunas bronquielectasias por tracción en la periferia de las bases pulmonares. Linfonodos paratraqueales inferiores derechos de hasta 10 mm. No se observa derrame pleural ni pericárdico. Corazón de tamaño normal. Calificaciones coronarias y valvular aórtica. Grandes vasos mediastínicos de calibre normal. Leve ateromatosis cálcica aórtica y de vasos supraaórticos. Esqueleto torácico sin lesiones traumáticas ni infiltrativas evidentes.

Impresión:
Nódulos pulmonares bilaterales de naturaleza indeterminada. Algunos fenómenos fibróticos pulmonares iniciales. Atelectasia parcial del lóbulo medio, de aspecto cicatricial. Ateromatosis cálcica aorto-coronaria.